INFORME DE TC DE TÓRAX

HALLAZGOS:
Árbol traqueo-bronquial principal permeable. Opacidades en vidrio esmerilado parchadas bilaterales, de predominio central, más confluentes en campo pulmonar derecho, donde se evidencian además opacidades nodulares sólidas irregulares y áreas de condensación por efecto gravitatorio en el LSD. Opacidades nodulares en vidrio esmerilado peribronquiales. No se observa nódulos sospechosos. Leve derrame pleural derecho. Atelectasia pasiva basal derecha. Corazón de tamaño normal. Calcificaciones coronarias. Aorta de calibre normal, con calcificaciones parietales. Tronco de la arteria pulmonar de calibre aumentado, mide 33 mm. No se observa adenopatías mediastínicas. Lesiones líticas difusas en la columna vertebral y esternón.

IMPRESIÓN:
Las opacidades en vidrio esmerilado y condensaciones descritas son de carácter inespecífico. Considerar en el diagnóstico diferencial hemorragia alveolar difusa vs infección. Leve derrame pleural derecho. Dilatación de la arteria pulmonar. Puede estar en contexto de hipertensión arterial pulmonar. Compromiso infiltrativo difuso de columna torácica y esternón, compatible con diagnóstico de referencia. Ateromatosis aorto-coronaria.